Informe de TC de tórax

Hallazgos:
Árbol tráqueo-bronquial principal permeable. Bandas atelectásicas en la base pulmonar izquierda. Nódulos subpleurales derechos de hasta 3 mm Nódulos calcificados bilaterales de 2 mm, benignos. No se observa derrame pleural. Linfonodos pretraqueales de hasta 9 mm. Grandes vasos mediastínicos de calibre normales, con placas de ateroma calcificadas en aorta y troncos supraaórticos. Corazón de tamaño normal. Signos de mastectomía izquierda.

Impresión diagnóstica:
Nódulos pulmonares bilaterales de naturaleza indeterminada. Ateromatosis cálcica aórtica y de troncos supraaórticos.